Hallazgos: Tráquea y vía aérea principal permeables. Pequeño divertículo traqueal lateral derecho. Pulmones bien insuflados, sin evidencias de condensaciones ni nódulos pulmonares evidentes. No se observan signos de derrame pleural ni neumotórax. Vasos mediastínicos de configuración habitual, sin imágenes endoluminales sugerentes de trombos. No se identifican linfonodos aumentados de tamaño en mediastino. Tamaño cardiaco normal. Aorta torácica de calibre normal.
Impresión diagnóstica: Examen sin signos de diseminación intratorácica.